TC de tórax

Hallazgos:
Vía aérea principal permeable. Escasas secreciones traqueales. Tubo traqueal con extremo distal a 29 mm de la carina. Ha aumentado la densidad de las opacidades pulmonares, actualmente corresponde a múltiples focos de condensación periféricos retractiles, que predominan en los lóbulos inferiores, con condensación casi completa de los segmentos basales de LII. Algunos de ellos se asocian a dilatación bronquial y leve distorsión de la arquitectura pulmonar. No se observa nódulos pulmonares sospechosos. Se ha agregado leve derrame pleural bilateral. Grandes vasos mediastínicos de trayecto y calibre normal. Catéter venoso de inserción periférica derecho con extremo distal en vena subclavia distal derecha. Corazón de tamaño normal, no se observa derrame pericárdico. Adenopatías para traqueales inferiores derechas, sin cambios. No se observa lesiones óseas de aspecto agresivo. Sonda de alimentación con extremo distal a nivel infradiafragmático. Esteatosis hepática.

Impresión diagnóstica:
Mayor extensión y densidad del compromiso pulmonar bilateral, con signos de organización. Leve derrame pleural bilateral. Resto del estudio sin variaciones significativas.